HALLAZGOS: Tráquea y bronquios principales permeables, de calibre conservado. Pulmones adecuadamente insuflados. No se observan focos de condensación ni nódulos. Grandes vasos mediastínicos de calibre conservado. La arteria pulmonar mide 25 mm, la aorta ascendente 22 mm y la descendente 20 mm. Corazón de tamaño normal. Pleura y pericardio sin alteraciones. No se observan linfonodos mediastínicos, hiliares ni parietales aumentados de tamaño. Estructura ósea sin hallazgos significativos.
IMPRESIÓN: Examen sin hallazgos patológicos.